Informe de TC de tórax

Hallazgos:
La colección en relación a músculos esternocleidomastoideo y pectoral mayor ha disminuido significativamente de tamaño. Articulación esternoclavicular y primera articulación estenocostal izquierda con distensión sinovial, sin cambios. Persiste colección hidroaerea con burbujas de gas en su espesor, en relación del hemitòrax izquierdo, que ha aumenta de tamaño midiendo actualmente 8.8 x 3.4 x 7.6 cm aproximadamente (previamente 7 x 2,7 x 6 cm). Enfisema paraseptal moderado a severo de predominio en lóbulos superiores Placas cálcicas parietales aórticas y coronarias Atelectasias subsegmentarias en LSI y ambos lóbulos inferiores. Árbol tráqueo-bronquial principal permeable. Grandes vasos mediastínicos de trayecto y calibre normal. No se observa linfonodos mediastínicos aumentados de tamaño. Corazón de tamaño normal.

Impresión diagnóstica:
Colección de la región apical del hemitórax izquierdo que ha aumentado de tamaño. Significativa disminución de las colecciones en la pared torácica. Resto sin cambios.